Informe de TC de tórax

Antecedentes clínicos:
Tumor testicular izquierdo, estudio de diseminación. No se cuenta con examen previo.

Hallazgos:
Vía aérea principal permeable. No se observa focos de condensación. Nódulo pulmonar de 3 mm en el segmento basal anteromedial del lóbulo inferior izquierdo (imagen 230). Grandes vasos mediastínicos permeables y de calibre normal. Corazón de tamaño normal. Glándula tiroides levemente aumentada de tamaño. No se observa adenopatías. Superficie pleural lisa, sin derrame. Hernias diafragmáticas posteriores bilaterales con contenido adiposo. No se observa lesiones óseas destructivas.

Impresión diagnóstica:
Pequeño nódulo pulmonar basal izquierdo, de naturaleza indeterminada.